Hallazgos: Árbol tráqueo-bronquial principal permeable. Condensaciones y atelectasias que comprometen parcialmente ambos lóbulos inferiores. Banda atelectásica subsegmentaria lingular. Derrame pleural bilateral de leve cuantía, mayor a izquierda. No se observa linfonodos mediastínicos aumentados de tamaño. Corazón de tamaño normal. Derrame pericárdico de leve cuantía. Tronco de la arteria pulmonar de calibre aumentado, con diámetro de 31 mm. Resto de grandes mediastínicos de calibre conservado.
Impresión: Condensaciones y atelectasias parciales de ambos lóbulos inferiores. Derrame pleural bilateral de leve cuantía. Derrame pericárdico. Aumento del calibre del tronco de la arteria pulmonar.